Informe de TC de tórax
Descripción de hallazgos: Examen limitado por artefactos de movimiento respiratorio y adquisición en espiración. Vía aérea principal permeable. No se observa focos de condensación. No se observa nódulos pulmonares sospechosos. Bandas parenquimatosas y signos de disminución de volumen en el lóbulo superior izquierdo, posiblemente residuales. Atelectasia parcial de lóbulos inferiores. No se observa derrame pleural ni neumotórax. Mínimo enfisema centrolobulillar bilateral. Tronco de la arteria pulmonar aumentado de calibre hasta 30 mm. Defecto de llene central en rama arterial pulmonar para el lóbulo superior derecho, con extensión a ramas segmentarias y subsegmentarias, en este estudio no angiográfico. Aorta torácica de calibre conservado, placas de ateromas parietales mixtas. Dudosa imagen hipodensa en el lumen yugular derecho, que pudiera corresponder a pequeño trombo o a artefacto por flujo. Linfonodos mediastínicos menores de 10 mm. Cámaras cardiacas de tamaño conservado, con una relación VD - VI menor de 1. Extensas calcificaciones en arterias coronarias. Hernia diafragmática posterior derecha con contenido adiposo. Esqueleto torácico sin lesiones destructivas.
Impresión diagnóstica: Signos de tromboembolismo pulmonar lobar, segmentario y subsegmentario derecho, según lo descrito. Aumento de calibre del tronco de la arteria pulmonar. Atelectasia bibasales.